INFORME DE TC DE TÓRAX

HALLAZGOS:
Traquea y bronquios fuentes permeables. Opacidades reticulares periféricas pulmonares bilaterales. No se observa bronquioelectasias ni áreas de panalización. Opacidades de relleno alveolar y en vidrio esmerilado en el lóbulo inferior izquierdo, de límites mal definidos, de densidad heterogénea, de predominio en la periferia de los segmentos basales. Nódulo de 4 mm en el segmento anterior del lóbulo superior izquierdo. Leve derrame pleural izquierdo. Extensas adenopatías mediastínicas paratraqueales superior derecha, subcarinales, periesofágicas e hiliares izquierdas, en estas últimas tres localizaciones dispuestas en conglomerados, con centro marcadamente hipodenso y algunas calcificaciones. No presenta un plano de clivaje con la pared del esófago y con aorta descendente. En el hilio izquierdo se asocian a disminución de calibre de las estructuras bronquiales para el bronquio del lóbulo inferior y oclusión de la arteria para dicho lobulo y de la vena pulmonar inferior izquierda. Linfonodos hiliares derechos de centro hipodenso de hasta 7 mm. No se observa neumotórax. Aorta torácica permeable y de calibre conservado, con extensas placas de ateroma parcialmente calcificadas, con algunas de superficies irregulares en aorta descendente. Corazón de tamaño normal. Extensas calcificaciones en plano valvular mitral y arterias coronarias. Leve cantidad de líquido pericárdico. Nódulo sólido suprarrenal izquierdo de 16 mm. Aplastamiento de cuerpo vertebral T12.

IMPRESIÓN:
Opacidades de relleno alveolar y en vidrio esmerilado en el lóbulo inferior izquierdo, de aspecto neoplásico. Adenopatías mediastínicas e hiliares bilaterales, con compromiso broncovascular en el hilio izquierdo y posiblemente de la pared del esófago. Leve derrame pleural izquierdo. Nódulo pulmonar izquierdo de naturaleza indeterminada. Nódulo sólido suprarrenal izquierdo que puede corresponder a implante secundario. Opacidades reticulares pulmonares bilaterales compatible con enfermedad pulmonar difusa.. Ateromatosis cálcica aórtica, de troncos supraaórticos y arterias coronarias.